TC de tórax

Hallazgos:
Se realiza adquisición helicoidal desde los ápices a las bases pulmonares posterior a la administración de medio de contraste. Se logra adecuada opacificación de arteria pulmonar y sus ramas hasta el nivel segmentario. No se identifican defectos de llene sugerentes de tromboembolismo pulmonar. El corazón es de tamaño normal. Pericardio sin alteraciones. No se observa desviación del septum interventricular. La relación VD/VI es menor a 1. Aorta y tronco supraaórticos principales permeables de calibre conservado. Ateromatosis cálcica del cayado aórtico. Adenopatías paraesófagicas y retrocrurales de hasta 2.8 cm de diámetro. Derrame pleural bilateral severo a izquierda y moderado a derecha, asociado a atelectasias pasivas de los lóbulos inferiores. No observo neumotórax. El examen en ventana ósea no demuestra hallazgos relevantes que consignar. Conglomerado de adenopatías cervicales inferiores izquierdas de 3.4 cm. En los cortes altos del abdomen se observa aerobilia y lesiones focales hepáticas hipodensas que deben ser estudiadas en forma dirigida.

Impresión diagnóstica:
Examen sin evidencias de tromboembolismo pulmonar agudo. Derrame pleural bilateral mayor a izquierda asociado a atelectasias pasivas de ambos lóbulos inferiores. Adenopatías paraesofágicas, retrocrurales y cervicales inferiores izquierdas.